DESCRIPCIÓN DE HALLAZGOS: Examen técnicamente adecuado, con buena opacificación de la arteria pulmonar y sus ramas. No se observan defectos de llene en el árbol arterial pulmonar compatibles con trombos. Tronco de la arteria pulmonar de 25 mm de diámetro. Cámaras cardiacas de tamaño conservado, con relación VD/VI < 1. Marcapasos pectoral izquierdo con electrodos en aurícula y dos en el VD, uno a la altura del tracto de salida y otro en la región apical. Este último sobrepasa el límite de la pared ventricular y se ubica adyacente a la pared torácica. Leve derrame pericárdico, mayor hacía anterior y basal, con densidad de hasta 25 UH Grandes vasos mediastínicos sin alteraciones. No se observan linfonodos mediastínicos aumentados de tamaño. Árbol traqueo-bronquial principal permeable. Condensación atelectásica basal posterior izquierda. Bandas atelectásicas subsegmentarias basales. Leve derrame pleural izquierdo con densidad de hasta 33 UH. Esqueleto torácico sin lesiones. Pequeña hernia hiatal por deslizamiento.
IMPRESIÓN: Examen sin evidencias de tromboembolismo pulmonar. Atelectasia-condensación basal izquierda y leve derrame pleural. Electrodo marcapasos con signos de perforación de la pared del VD. Leve derrame pericárdico. Pequeña hernia hiatal por deslizamiento.